Tomografía computada de tórax
Descripción de hallazgos: Examen realizado con protocolo de baja dosis. Vía aérea principal permeable. No se observa imágenes de condensación. Han aumentado significativamente en número y tamaño, los quistes pulmonares con respecto al examen del 2013. Las lesiones quísticas en examen actual mantienen distribución al azar, son de distintos tamaños, observando incremento en el número de los de ubicación subpleural. Los quistes de mayor tamaño tienden a ser de ubicación subpleural en relación a la pleura mediastínica. Miden hasta 65mm en el segmento apicopoasterior del LSI y 47mm en el segmento anterior del LSD respectivamente. El quiste lingular descrito en examen previo se observa de similar gran tamaño. Persiste nódulo pulmonar parcialmente calcificado apical izquierdo, de 7 mm. Suturas metálicas y bandas densas parenquimatosas en los lóbulos superiores, de aspecto residual. Pericardio sin alteraciones. No se observa derrame pleural. Engrosamiento pleural izquierdo con algunas calcificaciones, compatible con cambios postpleurodesis. No se observa neumotórax ni neumomediastino. Grandes vasos mediastínicos de trayecto y calibre normales. Corazón de tamaño normal. No se observan adenopatías mediastínicas. Tiroides aumentado de tamaño.
Impresión diagnóstica: Enfermedad pulmonar quística con progresión respecto a estudio previo, compatible con diagnostico de referencia. Nódulo pulmonar apical izquierdo, parcialmente calcificado. Engrosamiento pleural izquierdo compatible con cambios post pleurodesis. Bocio.